Descripción de hallazgos:
Árbol tráqueo-bronquial principal permeable. Pulmones bien insuflados, sin imágenes de condensación. Pequeño nódulo benigno calcificado de 3 mm en el segmento posterior del lóbulo superior derecho. Grandes vasos mediastínicos de trayecto y calibre normal. No se observa derrame pleural ni derrame pericárdico. No se observa linfonodos mediastínicos aumentados de tamaño. Corazón de tamaño normal. Esqueleto óseo sin evidencia de lesiones destructivas ni infiltrativas.

Impresión diagnóstica:
Examen sin hallazgos de significado patológico.